Informe de TC de tórax

Hallazgos:
Árbol traqueo-bronquial principal permeable. Cambios postquirúrgicos en mediastino y pulmón izquierdo, con disminución de volumen del hemitórax ipsilateral y ascenso del hemidiafragma, determinando desviación de las estructuras mediastínicas. Material de sutura en mediastino, língula y lóbulo inferior izquierdo. Atelectasias subsegmentarias en língula y del lóbulo inferior izquierdo. Parénquima pulmonar sin imágenes de condensación. No han aparecido nódulos sospechosos. Superficie pleural sin alteraciones. No se observa derrame pericárdico. La imagen nodular con densidad de partes blandas ubicado en el aspecto anterior del arco aórtico impresiona de leve menor tamaño respecto estudio previo. Corazón de tamaño normal, desplazado a izquierda, contacta la pared anterior del hemitórax izquierdo. Tronco de la arteria pulmonar de calibre conservado. Grandes vasos mediastínicos de calibre normal. No se aprecian adenopatías mediastínicas. No se observan lesiones óseas traumáticas ni destructivas evidentes. Reservorio de quimioterapia en hemitórax superior derecho con extremo distal del catéter en vena cava superior.

Impresión:
Estudio sin evidencias de recidiva local de tumor mediastínico. Imagen nodular en mediastino anterior, de leve menor tamaño. Resto del estudio sin cambios.